Informe de TC de tórax
Descripción de hallazgos: Árbol traqueobronquial principal permeable. Nódulo sólido de 5 mm en el segmento posterior del lóbulo superior derecho, sin cambios respecto estudio previo. Engrosamiento pleuropulmonar irregular apical bilateral, sin cambios respecto estudio previo. Tres bullas en el lóbulo segmento apicoposterior de lóbulo superior izquierdo. Dos imágenes quísticas en el segmento medial del lóbulo medio y en el segmento basal anterior del lóbulo inferior derecho, sin cambios. Superficie pericárdica sin alteraciones. Corazón de tamaño normal. Grandes vasos mediastínicos de calibre trayecto normales. No se observan linfonodos mediastínicos ni hiliares aumentados de tamaño. No se observan lesiones óseas traumáticas ni destructivas. Pequeña hernia diafragmática posterior derecha con contenido adiposo, sin cambios.
Impresión diagnóstica: Nódulo pulmonar de lóbulo superior derecho, de naturaleza benigna (sin cambios en los últimos dos años). Engrosamiento pleuropulmonar de lóbulos superiores, sin cambios respecto estudio previo.